TC de tórax
Descripción de hallazgos: Examen técnicamente adecuado, con buena opacificación de la arteria pulmonar y sus ramas. No se observan defectos de llene en el árbol arterial pulmonar compatibles con trombos. Tronco de la arteria pulmonar de 31 mm de diámetro. Corazón aumentado de tamaño a expensas de crecimiento de ambas aurículas. Válvula mitral protésica. Relación VD/VI < 1. Los restantes grandes vasos mediastínicos sin alteraciones. Placas marginales calcificadas en el arco aórtico y en vasos supraaórticos. No se observan linfonodos mediastínicos aumentados de tamaño. No se observa derrame pleural ni pericárdico. Vía aérea principal permeable. Atelectasias subsegmentarias bibasales. No se observa imágenes de condensación ni nódulos pulmonares mayores de 5 mm. Cambios degenerativos multisegmentarios de la columna dorsal. Suturas metálicas de esternotomía continuas. Hernia diafragmática posterior derecha de 62 mm, con contenido adiposo, sin signos de complicación.
Impresión: Examen sin evidencia de tromboembolismo pulmonar. Dilatación del tronco de la arteria pulmonar. Cardiomegalia. Atelectasias subsegmentarias bibasales. Ateromatosis calcificada aórtica y de vasos supraaórticos. Hernia diafragmática posterior derecha sin signos de complicación.